TC de tórax

Hallazgos:
Tráquea y bronquios principales permeables. No se observan imágenes de condensación. No se han agregado nódulos pulmonares de aspecto sospechoso. Bandas atelectásicas en lóbulo superior derecho y ambas bases pulmonares, sin variación. Superficies pleurales y pericardio sin alteraciones. Aorta de calibre y trayecto normales. Restantes grandes vasos mediastínicos de calibre y trayecto conservados. Corazón de tamaño normal. No se identifican linfonodos mediastínicos ni axilares mayores de 10 mm. Pequeños linfonodos paracardíacos menores de 4 mm, sin cambios. Reservorio de quimioterapia en región pectoral derecha, con extremo distal del catéter en vena cava superior. El resto del estudio no muestra nuevos hallazgos relevantes que consignar.

Impresión:
Control de cáncer de colon, sin evidencia de diseminación torácica.